TC DE TÓRAX

DESCRIPCIÓN DE HALLAZGOS:
Adecuado contraste de arteria pulmonar y sus principales ramas. La arteria pulmonar mide 2.6 cm. a nivel del tronco principal. No se observan signos de tromboembolismo pulmonar. Cámaras cardíacas de adecuada amplitud con relación VD-VI menor a 1. Arterias mediastínicas y sus principales ramas de calibre y trayecto conservado. No se observan linfonodos aumentados de tamaño a nivel mediastínico ni hiliar. No se aprecian alteraciones pulmonares.

IMPRESIÓN DIAGNÓSTICA:
Examen negativo para tromboembolismo pulmonar.